TC de tórax
Hallazgos: Árbol traqueo-bronquial principal permeable. Discreto engrosamiento de las paredes bronquiales. Signos de enfermedad intersticial difusa pulmonar caracterizada por retículo periférico, con gradiente apico-basal, tenue engrosamiento de los septos interlobulillares, algunas bronquiolectasias por tracción y escaso vidrio esmerilado. No se observa panal. No se observa nódulos mayores de 4 mm. Superficies pleurales y pericardio sin alteraciones. Corazón de tamaño normal. Algunas placas coronarias ateromatosas calcificadas Grandes vasos mediastínicos de trayecto y calibre normales. Placas ateromatosas calcificadas aorticas. No se observa linfonodos mediastínicos mayores de 10 mm. Esqueleto torácico sin lesiones traumáticas ni infiltrativas evidentes. Signos de daño hepático crónico asociado a lesiones focales hepáticas densidades y presencia de várices esofagogástricas.
Impresión: Enfermedad intersticial difusa con elementos de fibrosis, con patrón de posible UIP. Ateromatosis coronaria y aortica calcificada.